Tomografía computada de tórax

Hallazgos:
Se obtuvo adecuada representación del territorio arterial pulmonar con la inyección de contraste endovenoso, se visualiza el tronco de la a arteria pulmonar de calibre normal, adecuada permeabilidad de las ramas hasta el nivel subsegmentario. En el parénquima pulmonar no se visualiza áreas de condensación que sugieran infartos pulmonares, hay atelectasia pasiva de los segmentos basales de ambos lóbulos inferiores. Derrame pleural bilateral de moderada cuantía, alcanzando espesores aproximados de 6 cm. a derecha y 7 cm. a izquierda, con una densidad espontánea del derrame de 10 UH en promedio. No se observa áreas de engrosamiento pleural, hay una proliferación nodular de tejidos blandos extrapleurales hacia posterior bilateral, y en las regiones epipericárdicas derecha e izquierda, asociado a engrosamiento significativo del plano correspondiente a ambos hemidiafragmas. En los cortes abdominales se advierte presencia de ascitis y engrosamiento omental nodular. No se observa adenopatías mediastínicas. Hay adenopatías en ambas cadenas mamarias internas y paracardiaca anterior. Aorta de calibre y trayecto normal. Corazón de tamaño normal. Leve derrame pericárdico.

Impresión:
Sin evidencias de tromboembolismo pulmonar actual. Moderado derrame pleural bilateral. Proliferación de tejidos blandos extrapleurales, masas nodulares epipericárdicas derecha e izquierda, adenopatías mamarias internas, ascitis y engrosamiento nodular omental, y de ambos hemidiafragmas, sugerentes de compromiso neoplásico, se sugiere estudio histológico y complementar con tomografía computada de abdomen y pelvis.